TC DE TÓRAX
ANTECEDENTES CLÍNICOS: Obs enfermedad pulmonar intersticial.
HALLAZGOS: Tráquea y bronquios permeables. Leve engrosamiento bronquial bilateral. Bronquiectasias cilíndricas y arrosariadas en el lóbulo medio. Enfisema pulmonar centrolobulillar y quistes enfisematosos principalmente en el pulmón derecho. No se observa derrame pleural. Aorta torácica y arteria pulmonar de calibre conservado. Placas de ateroma en la pared aórtica y en arterias coronarias. Corazón de tamaño normal. Leve engrosamiento y líquido pericárdico. No se observan adenopatías hiliares o mediastínicas. Linfonodos cervicales inferiores y axilares normales. Hernia diafragmática posterior izquierda con contenido adiposo que simula una lesión nodular. Estructura ósea sin lesiones.
IMPRESIÓN DIAGNÓSTICA: Signos inflamatorios bronquiales. Bronquiectasias en el lóbulo medio. Enfisema pulmonar. Aterosclerosis aórtica y coronaria.